TC DE TÓRAX

ANTECEDENTES CLÍNICOS:
Nódulo pulmonar operado.

HALLAZGOS:
Tráquea y bronquios permeables. Pequeño traqueocele. No se identifican focos de condensación. Bandas parenquimatosas cicatriciales como cambios quirúrgicos en el lóbulo inferior derecho. No se identifican nódulos pulmonares. Superficies pleurales normales. Corazón y grandes vasos aspecto tomográfico conservado. Linfonodos hiliares y mediastínicos de tamaño normal.

IMPRESIÓN DIAGNÓSTICA:
Nódulo pulmonar derecho operado. Cambios quirúrgicos.